TC de tórax
Descripción de hallazgos: Árbol traqueo-bronquial principal permeable. Pulmones adecuadamente insuflados, sin imágenes de condensación ni nódulos. Superficies pleurales y pericardio sin alteraciones. Corazón aumentado de tamaño a expensas de cavidades izquierdas. Grandes vasos mediastínicos de trayecto y calibre normales. Calcificación leve en la cara anterior de la aorta ascendente y cayado. Clips quirúrgicos en mediastino anterior. No se observan linfonodos mediastínicos aumentados de tamaño. Esqueleto torácico sin lesiones. No hay contacto directo de la tabla interna de esternón con estructuras cardíacas, o grandes vasos del mediastino
Impresión: Mínima ateromatosis aórtica. Aumento de tamaño de cavidades izquierdas.